TOMOGRAFÍA COMPUTADA DE TÓRAX
HALLAZGOS: Vía aérea principal permeable. No se observa focos de condensación ni nódulos pulmonares de carácter sospechoso. Pequeño nódulo calcificado apical derecho asociado a dilatación bronquiolar, benigno. Otros nódulos calcificados pequeños, también benignos. Trazas de enfisema centroacinar. Leve derrame pleural izquierdo. Grandes vasos mediastínicos permeables. Corazón de tamaño aumentado por dilatación de las cámaras izquierdas. No se observa derrame pericárdico. Grandes adenopatías cervicales inferiores izquierdas, axilares y retropectorales bilaterales, así como en las cadenas mamarias internas, las mayores cervicales inferiores izquierdas de 39 mm, determina desplazamiento y leve compresión de vasos venosos, observándose circulación colateral venosa en la pared torácica anterior y lateral. Linfonodos hiliares derechos calcificados. Calcificaciones mamarias derechas. Sin lesiones óseas de carácter destructivo. Muy pequeños nódulos hipodensos tiroideos.
IMPRESIÓN: Adenopatías cervicales, axilares y en cadenas mamarias internas, posiblemente en contexto de diagnóstico de referencia. Leve derrame pleural izquierdo. Dilatación de cámaras cardíacas izquierdas.